Informe de TC de tórax
Descripción de hallazgos: Árbol traqueo-bronquial principal permeable. Atelectasia de aspecto secuelar del lóbulo superior derecho, con múltiples imágenes quísticas comunicadas en su interior, que impresionan corresponder a bronquiectasias. Se asocia también a hiperinsuflación compensatoria del lóbulo medio. No se observan imágenes de condensación. Nódulos pulmonares parcialmente calcificados, en el segmento basal posterior del lóbulo inferior derecho y en lóbulo medio, que miden 9 y 5 mm respectivamente (imágenes 87 y 124) Nódulo pulmonar sólido peribronquial, de morfología triangular, en el segmento basal posterior del lóbulo inferior derecho, de 8 mm. (imagen 141). No se observa derrame pleural ni pericárdico. Corazón de tamaño normal. Grandes vasos mediastínicos de trayecto y calibre normales. Ateromatosis aortocoronaria y de vasos supraaórticos. No se observan linfonodos mediastínicos aumentados de tamaño. Esqueleto torácico sin lesiones. Nódulo hipodenso tiroideo izquierdo.
Impresión: Atelectasia del lóbulo superior derecho, de aspecto secuelar. Nódulos pulmonares parcialmente calcificados, de aspecto granulomatoso. Nódulo pulmonar sólido en el lóbulo inferior derecho, inespecífico. Ateromatosis aortocoronaria vasos supraaórticos. Nódulo tiroideo izquierdo.